TC de tórax

Descripción de hallazgos:
Árbol traqueo-bronquial principal permeable. Pulmones sin imágenes de condensación. Nódulo alargado de 6 mm en la cisura menor, con aspecto de linfonodo (imagen 158). No se observa nódulos sospechosos. Superficies pleurales y pericardio sin alteraciones. Corazón aumentado de tamaño a expensas de las aurículas. Grandes vasos mediastínicos de trayecto y calibre normales. Ateromatosis calcificada aórtica y de ramas supraaórticas. No se observa linfonodos mediastínicos aumentados de tamaño. Esqueleto torácico sin lesiones traumáticas ni infiltrativas evidentes. Nódulo tiroideo derecho hipodenso de 19 mm y otro izquierdo de 9 mm. Pequeño cálculo calcificado de 2 mm en el seno renal izquierdo. Moderada dilatación de la vía biliar intra y extrahepática hasta 15 mm en el colédoco. Nódulo suprarrenal izquierdo de 19 mm, con densidad de -16 UH.

Impresión:
Nódulos tiroideos bilaterales. Ateromatosis calcificada aórtica. Dilatación de vía biliar intra y extrahepática. Nódulo suprarrenal izquierdo compatible con adenoma. Nefrolitiasis izquierda no obstructiva.